Informe de TC de tórax

Descripción de hallazgos:
Vía aérea principal permeable. Leve engrosamiento bronquial, de predominio en lóbulo superior izquierdo y língula. Disminución de volumen del lóbulo superior izquierdo con engrosamiento pleuropulmonar apical de aspecto cicatricial. Similares cambios se observan en el segmento superior del lóbulo inferior izquierdo, aunque de significativa menor cuantía. En el lóbulo superior izquierdo se identifican numerosas opacidades nodulares de hasta 6 mm de predominio periféricos, engrosamiento liso de los septos y tenue vidrio esmerilado. Se observan además algunas imágenes cistoídeas de hasta 9 mm, que impresionan corresponder a enfisema. Existen algunos otros pequeños nódulos menores de 4 mm, por ejemplo, en el lóbulo superior derecho (imagen 95), segmento superior del lóbulo inferior derecho (imagen 202) y en segmento basal posterior izquierdo (imagen 285), que podrían corresponder a focos de impactación mucosa. Grandes vasos mediastínicos de calibre y trayecto normales. Corazón de tamaño normal. Pericardio sin alteraciones. No se observa derrame pleural. No se observan adenopatías mediastínicas. Esqueleto torácico sin lesiones de aspecto infiltrativo. Disminución de altura del aspecto anterior del cuerpo vertebral de L1. Cambios degenerativos en columna dorsal baja - lumbar.

Impresión diagnóstica:
Engrosamiento pleuro-parenquimatoso apical izquierdo y atelectasia en segmento superior de lóbulo inferior izquierdo de aspecto cicatricial. Opacidades nodulares y opacidad en vidrio esmerilado en el lóbulo superior izquierdo, de aspecto inflamatorio infeccioso. No se observan hallazgos sugerentes de una TBC activa.